Hallazgos:
Vía aérea principal permeable. Engrosamiento difuso de las paredes bronquiales. No se observa focos de condensación. Bandas atelectásicas bibasales. Dos nódulos de 4 mm en la língula (imagen 161 y 194). Otros nódulos ovalados paracisurales bilaterales con aspecto a linfonodos intrapulmonares. Leve enfisema pulmonar paraseptal y trazas de enfisema centroacinar. No se observa derrame pleural. Grandes vasos mediastínicos de calibre normal. Corazón de tamaño normal. Calcificaciones en arterias renales. Leve entidad líquido pericárdico. No se observaron adenopatías. Sin lesiones óseas de carácter agresivo.

Impresión diagnóstica:
Pequeños nódulos pulmonares lingulares, de naturaleza indeterminada. Ateromatosis coronaria. Enfisema pulmonar.